Tomografía computada de tórax

Antecedentes:
Tromboembolismo pulmonar, embarazo de 33+ dos semanas.

Hallazgos:
Contraste subóptimo del territorio arterial pulmonar, en estas condiciones, no se observa defectos de llene en las ramas principales de la arteria pulmonar ni en sus ramas lobares. El tronco de la arteria pulmonar de calibre normal, mide 27 mm. Corazón de tamaño normal, no se observa derrame pericárdico. Aorta torácica permeable y de calibre normal, como variante anatómica se observa una arteria subclavia derecha aberrante. No se observa derrame pleural. Vía aérea principal permeable. No se observa focos de condensación ni nódulos pulmonares sospechosos. Esqueleto torácico sin lesiones.